Tomografía computada de tórax

Hallazgos:
Árbol tráqueo-bronquial principal permeable. Tubo endotraqueal con extremo distal a 16 mm de la carina. Grandes vasos mediastínicos de trayecto y calibre normal. En el segmento superior del lóbulo inferior izquierdo se observa una masa de 50 mm. Se observa otra masa de 58 mm a nivel del hilio izquierdo. Se observa una masa de densidad de partes blandas a nivel del mediastino medio y posterior, que desplaza el esófago y engloba a la traquea y bronquios principales que mide aproximadamente 96 mm de diámetro mayor. Que impresiona infiltrar el receso pericárdico superior. Focos de condenación de ambos lóbulos inferiores. Áreas de opacidad en vidrio esmerilado, extensas, de predominio en ambos lóbulos superiores, mayor a derecha. Leve derrame pleural bilateral. Corazón de tamaño normal.

Impresión:
Masas pulmonar e hiliar izquierdas y masa mediastínica de aspecto neoplásico. Condensación basal bilateral. Las opacidades en vidrio esmerilado pueden estar en contexto de sd. de distress respiratorio. Derrame pleural bilateral laminar.